TC de tórax
Antecedentes clínicos: Sepsis.
Descripción de hallazgos: Tráquea y bronquios permeables. Signos de lobectomía inferior derecha con condensación, elementos de sutura y clips quirúrgicos a este nivel. No se identifican lesiones nodulares. Hidroneumotórax derecho leve a moderado. Tubo de drenaje que ingresa por la pared lateral derecha con extremo en la región basal. Otro tubo de drenaje ingresa por la pared lateral izquierda, cruza el mediastino y se ubica en la región superior derecha hacía anterior. Leve derrame pleural izquierdo sin signos de complicación. Atelectasia del lóbulo inferior izquierdo en relación al derrame. Nódulo de 15 mm en el lóbulo superior izquierdo. Leve neumotórax izquierdo. Aorta torácica y arteria pulmonar de calibre conservado. Corazón de tamaño normal. No se observan adenopatías hiliares o mediastínicas. Fractura ósea y condrocostal de la cuarta costilla derecha. Moderado enfisema la pared torácica, mayor derecha y hacía anterior.
Impresión diagnóstica: Cambios quirúrgicos de lobectomía inferior derecha. Condensación y atelectasia adyacente. Hidroneumotórax derecho leve a moderado. Leve derrame pleural izquierdo. Atelectasia pasiva del lóbulo inferior izquierdo. Nódulo pulmonar izquierdo. Enfisema de pared torácica.